Tomografía computada de tórax

Hallazgos:
Examen técnicamente adecuado, con buena opacificación de la arteria pulmonar y sus ramas. No se observan defectos de llene en el árbol arterial pulmonar compatibles con trombos. Tronco de la arteria pulmonar de 22 mm de diámetro. Cámaras cardiacas de tamaño conservado, con relación VD/VI < 1. Tráquea y bronquios principales permeables. Leve engrosamiento de las paredes bronquiales, sin cambios significativos. No se observan focos de consolidación ni nódulos pulmonares mayores a 5 mm. Atelectasias subsegmentarias en los lóbulos inferiores. Enfisema centrolobulillar, sin cambios. Superficie pleural y pericárdica sin alteraciones. Corazón de tamaño normal. Ateromatosis cálcica de arterias coronarias. Grandes vasos mediastínicos de trayecto y calibre normal. Placas ateromatosas parcialmente calcificadas en aorta y vasos supraaórticos. No se observan linfonodos aumentados de tamaño. Esqueleto torácico sin evidencia de lesiones traumáticas o infiltrativas. Reservorio de quimioterapia la región pectoral izquierda con extremo distal en vena cava superior.

Impresión:
Examen sin evidencia de tromboembolismo pulmonar. Enfisema centrolobulillar. Leve engrosamiento de las paredes bronquiales. Ateromatosis aortocoronaria y de troncos supraaórticos.